Tomografía computada de tórax

Descripción de hallazgos:
Arteria pulmonar de calibre normal, con adecuada opacificación a nivel del tronco y ramas principales, sin defectos de llene endoluminales. Traquea y bronquios principales permeables. Campos pulmonares bien expandidos. No hay evidencia de condensaciones. Pequeño nódulo càlcico, de 3mm en el vértice derecho. No se observa derrame pleural. Corazón de tamaño normal. Aorta de calibre normal, permeable, vasos supra aorticos de configuración normal.

Impresión:
Examen negativo para TEP.